INFORME DE TC DE TÓRAX
HALLAZGOS: Vía aérea principal permeable. Foco de condensación en el lóbulo superior derecho, con predominio en el segmento posterior, y pequeños focos satélites en el parénquima adyacente. Disminución de volumen del lóbulo inferior derecho, con remisión casi completa del foco de condensación de los segmentos basales. Disminución de derrame pleural a derecha y remisión completa a izquierda. Corazón de tamaño normal. No se observa derrame pericárdico. Vasos mediastínicos principales de calibre normal. Calcificaciones parietales aórticas. Adenopatías paratraqueales y cervicales inferiores izquierdas hasta 11 mm. Hernia hiatal por deslizamiento, sin variaciones. Esqueleto torácico sin lesiones destructivas. Espondilosis dorsal.
IMPRESIÓN DIAGNÓSTICA: Foco de condensación del lóbulo superior derecho, compatible con neumonia. Disminución del derrame pleural bilateral y remisión significativa del foco de condensación del LID. Pequeñas adenopatías mediastínicas y cervicales inferiores izquierdas.